DESCRIPCIÓN DE HALLAZGOS:
Tubo endotraqueal a 17 mm de la carina. Algunas secreciones traqueales alrededor de tubo. Resto de la vía aérea impresiona de calibre normal y permeable. Pulmones con artefactos de movimiento y poco insuflados. En estas condiciones se observa atelectasia parcial de la língula y de ambos lóbulos inferiores. Derrame pleural bilateral, moderado a severo a derecha y leve a izquierda. Derrame pericárdico leve. No se observa linfonodos mediastínicos mayores de 10 mm. Linfonodo retrocrural de 8 mm. Grandes vasos mediastínicos permeables. Calcificación leve de la aorta torácica. Arteria pulmonar impresiona de diámetro normal en este estudio no gatillado. Catéter venoso yugular izquierdo y otro en vena subclavia izquierda con extremos distales en vena cava superior. Sonda nasoenteral con extremo distal en estómago. Tiroides multinodular. Estructuras óseas visibles sin lesiones evidentes. Cambios degenerativos articulares esternoclaviculares.

IMPRESIÓN:
Derrame pleural bilateral, moderado a severo a derecha y leve a izquierda. Atelectasias parciales de ambos lóbulos inferiores y de la língula.